TC de tórax

Hallazgos:
Árbol tráqueo-bronquial principal permeable. Grandes vasos mediastínicos de trayecto y calibre normal. Pulmones bien insuflados. Persisten áreas de fibrosis caracterizadas por densidades reticulares, vidrio esmerilado y bronquiolectasias por tracción, de predominio en segmentos posteriores y basales en forma bilateral, sin cambios significativos respecto a examen previo. Enfisema paraseptal y centrolobulillar en lóbulos pulmonares superiores, de igual extensión que en control previo. Nódulos calcificados menores de 5 mm sin cambios. No se observa derrame pleural ni neumotórax. No se observa linfonodos mediastínicos aumentados de tamaño. Corazón de tamaño normal. Ateromatosis aortica.

Impresión:
Control Ca de colon sin hallazgos de diseminación secundaria en tórax. Áreas de fibrosis pulmonar y enfisema sin cambios significativos respecto a examen previo. Nódulos pulmonares calcificados sin cambios. Ateromatosis aortica.